Informe de TC de tórax

Descripción de hallazgos:
Tráquea y bronquios de calibre normal, permeables. Nódulos de 2 mm calcificados en segmentos apical de lóbulo superior derecho y segmento apicoposterior del lóbulo superior izquierdo, benignos. Pequeño nódulo sólido poligonal de 4 mm en el segmento basal posterior del lóbulo inferior derecho (imagen 179). No se observa nódulos de aspecto sospechoso. No se identifica áreas de condensación. No hay evidencias de derrame pleural. Corazón de tamaño normal. Arteria pulmonar de calibre normal. Aorta de calibre y trayecto normales. No se definen adenopatías mediastínicas. Glándula tiroides aumentada de tamaño y de estructura heterogénea. Nódulo sólido mamario izquierdo de 18 mm, de contorno lobulado. No se identifica lesiones óseas de carácter destructivo. Focos de adelgazamiento del parénquima renal derecho, de aspecto cicatricial.

Impresión:
Nódulo mamario izquierdo de naturaleza indeterminada, que se sugiere estudiar dirigidamente. Bocio leve.